TC de tórax

Hallazgos:
Árbol traqueo-bronquial principal permeable. Pulmones adecuadamente insuflados, presenta leve enfisema paraseptal y centrolobulillar de predominio en lóbulos superiores. Foco de condensación en segmento lingular superior, mal delimitado, otro foco periférico en el lóbulo inferior izquierdo. Numerosas opacidades centrolobulillares, algunas de patrón en árbol en brote en el campo pulmonar izquierdo, y algunos focos en el campo pulmonar derecho con aspecto de bronquiolitis. Nódulo de 4 mm en lóbulo inferior derecho (imagen 204). Superficies pleurales y pericardio sin alteraciones. Corazón de tamaño normal. Ateromatosis con placas parcialmente calcificadas en las paredes aórticas, tanto segmento ascendente, arco como segmento descendente. Grandes vasos mediastínicos de trayecto y calibre normales. No se observan linfonodos mediastínicos aumentados de tamaño. Esqueleto torácico sin lesiones traumáticas ni infiltrativas evidentes. Calcificación ligamento longitudinal anterior dorsal baja.

Impresión:
Focos de condensación y extensa bronquiolitis de predominio en el campo pulmonar izquierdo, sugiere proceso inflamatorio - Infeccioso. Ateromatosis aórtica. Leve enfisema.